Informe de TC de tórax

Hallazgos:
Vía aérea central permeable. No se observan focos de condensación. Banda atelectásica basal izquierda sin cambios respecto a examen anterior. No se observa derrame pleural ni neumotórax. Grandes vasos mediastínicos de trayecto y calibre normales. Cavidades cardíacas de tamaño normal. No se observa derrame pericárdico. Linfonodos mediastínicos sin cambios, todos menores de 10 mm. Implantes mamarios bilaterales.

Impresión diagnóstica:
Examen sin evidencias diseminación intratorácica de enfermedad de base.